TC de tórax

Descripción de hallazgos:
Vía aérea principal permeable con algunas secreciones en su interior. Pulmones con fino retículo subpleural de predominio en lóbulos inferiores, más acentuado a derecha y en el lóbulo medio, asociado a algunas áreas de engrosamiento septal liso, algunos micronódulos calcificados y escasos focos parcheados de vidrio esmerilado en los mismos segmentos. Sin panal ni bronquiolectasias por tracción y ya presente en estudio previo. No se observa nódulos de carácter sospechoso. Trazas de enfisema centroacinar a izquierda y leve enfisema paraseptal. Al menos 3 placas placas pleurales parcialmente calcificadas bilaterales, la de mayor tamaño en la cúpula diafragmática derecha de 53 x 50 mm en sus ejes anteroposterior y transverso. Corazón de tamaño normal. Pericardio sin alteraciones. Dos linfonodos prominentes de hasta 10mm subaórticos. Grandes vasos mediastínicos de trayecto y calibre normales. Aorta con múltiples placas de ateroma parcialmente calcificadas, algunas hipodensas de superficie ulcerada en el arco aórtico. Esqueleto torácico sin lesiones traumáticas ni infiltrativas evidentes.

Impresión diagnóstica:
Sin evidencias de diseminación secundaria. Signos de enfermedad pleuropulmonar relacionada a asbesto Leve enfisema pulmonar. Ateromatosis aórtica.